Hallazgos:
Árbol traqueo-bronquial principal permeable. Leve engrosamiento bronquial difuso. Pulmones con opacidades parcheadas en vidrio esmerilado y condensaciones, bilaterales, de leve predominio periférico y que compromete todos los lóbulos pulmonares. No se identifican nódulos pulmonares mayores de 5 mm de diámetro. No se identifica derrame pleural. Pericardio sin alteraciones. Corazón de tamaño normal. Grandes vasos mediastínicos de trayecto y calibre normales. Tronco arteria pulmonar de 27 mm de diámetro. Leve ateromatosis calcificada aórtica. Linfonodos mediastínicos de tamaño normal. Esqueleto torácico sin lesiones traumáticas ni destructivas evidentes. No segmento visible en abdomen destaca hígado disminuido de densidad de forma difusa, sugerente esteatosis hepática

Impresión:
Neumonía multifocal con hallazgos altamente sugerentes de neumopatía por CoVID-19. Leve ateromatosis calcificada aórtica. Esteatosis hepática.